Hallazgos:
Árbol tráqueo-bronquial principal permeable. Focos de relleno alveolar bilaterales, nodulares e irregulares, que presentan significativo aumento de tamaño respecto a control previo. Se asocian a tenues áreas en vidrio esmerilado adyacentes. Los mayores se ubican en segmentos basales laterales de ambos lóbulos inferiores. A derecha mide 33 mm y a izquierda 31 mm. (Medían 21 y 30 mm respectivamente) No se observa derrame pleural. Grandes vasos mediastínicos de trayecto y calibre normal. No se observa linfonodos mediastínicos aumentados de tamaño. Corazón de tamaño normal. Vía venosa derecha con extremo distal en vena cava superior.

Impresión:
Focos de relleno alveolar bilaterales con áreas en vidrio esmerilado adyacentes, compatibles con cuadro infeccioso multifocal, dado características pueden corresponder a etiología fúngica.